INFORME DE TC DE TÓRAX

DESCRIPCIÓN DE HALLAZGOS:
Tráquea y árbol bronquial principal permeable. No se observan focos de condensación. Disminución de volumen de lóbulo inferior izquierdo. Aumento de tamaño de los nódulos pulmonares del LII, que antes medían 8 y 13 mm, actualmente miden 12 (imagen 288) y 19 mm (imagen 293) en sus diámetros máximos. Ha aparecido una opacidad nodular sólida de 14 mm en el lóbulo inferior izquierdo, en el segmento basal anteromedial, contacta la cisura mayor (262). Restantes nódulos pulmonares bilaterales pequeños no han variado en número ni tamaño. Enfisema pulmonar centrolobulillar leve y paraseptal sustancial, sin cambios. Han aumentado las bandas parenquimatosas atelectásicas en lóbulos inferiores. No se observa derrame pleural. Corazón con leve aumento de tamaño de la aurícula izquierda, sin derrame pericárdico. Tenues calcificaciones en velos de la válvula aórtica. Grandes vasos mediastínicos de calibre normal. Ateromatosis parcialmente calcificada del arco aórtico, aorta descendente y vasos supraaórticos. Arterias bronquiales dilatadas hasta 3 mm. Adenopatías hiliares bilaterales de hasta 16 mm a izquierda, que han aumentado de tamaño (previo 10 mm). Pequeño linfonodo retrocrural derecho de 6 mm. Hernia hiatal por deslizamiento con contenido adiposo y líquido. No se identifica lesiones óseas de aspecto agresivo. Fracturas costales del cuarto al sexto arcos costales anteriores izquierdos, sin desplazamiento significativo y con signos de consolidación en evolución. Reservorio de quimioterapia en región pectoral izquierda, con extremo distal de catéter en vena innominada.

IMPRESIÓN:
Aumento de tamaño de dos nódulos del lóbulo inferior izquierdo y de las adenopatías hiliares. Nuevo nódulo en el lóbulo inferior izquierdo. Enfisema pulmonar. Ateromatosis aórtica y de vasos supraaórticos. Hernia hiatal. Fracturas costales anteriores izquierdas.